HALLAZGOS:
Catéter central izquierdo con extremo distal en vena braquicefálica izquierda. Árbol traqueo-bronquial principal permeable, identificándose imágenes endoluminales en bronquio principal derecho y pared ántero-lateral derecha de la tráquea con algunas calcificaciones en su interior, sin cambios en imagen con respecto a examen previo. No se movilizan con reflejo de tos No se observan focos de condensación. Opacidades reticulares pulmonares bilaterales de distribución subpleural, con predominio en bases sin cambios significativos respecto a examen previo. Pequeñas imágenes nodulares subpleurales y pericisurales. En bronquiectasias y bronquielectasias por tracción. No se observa panal. Nódulos pulmonares bilaterales visualizados en los estudios previos permanecen sin variaciones significativas. Nódulo de mayor tamaño se encuentra en el lóbulo superior derecho en su segmento apical de 10 mm (imagen 36) Mínimo enfisema pulmonar. Sin derrame pleural ni pericárdico. Corazón de tamaño normal Grandes vasos mediastínicos de calibre y trayecto normales. Se observan calcificaciones parietales en arco aórtico y coronarias. Adenopatías mediastínicas e hiliares permanecen de similar tamaño. El esqueleto torácico con cambios degenerativos. Sin lesiones traumáticas ni destructivas evidentes

IMPRESIÓN:
Enfermedad pulmonar intersticial con elementos de fibrosis sin mayores cambios, se ha hecho más evidente patrón micronodular, que podría traducir una reacción sarcoidea. Múltiples nódulos pulmonares y adenopatías mediastínicas, estables.